TOMOGRAFÍA COMPUTADA DE TÓRAX
HALLAZGOS: Vía aérea principal permeable. No se observa imágenes de condensación. Bandas densas de aspecto residual en el lóbulo inferior izquierdo. No se observa derrame pleural. Grandes vasos mediastínicos de calibre normal. Corazón de tamaño normal. Linfonodos subcarinales de mayor tamaño, previamente medían hasta 22 mm, actualmente miden 25 mm en el eje menor. Han aparecido adenopatías hiliares derechas de hasta 15 mm. Linfonodos supraclaviculares izquierdos y mediastínicos paratraqueales superiores e inferiores bilaterales, prevasculares y subaórticos sin variaciones significativas de tamaño respecto a estudio previo. Signos de ascenso gástrico al tórax. Nódulos tiroideos bilaterales sin cambios. Reservorio en pared torácica anterior izquierda con catéter con extremo en vena cava superior.
IMPRESIÓN DIAGNÓSTICA: Adenopatías subcarinales de mayor tamaño que en estudio previo. Adenopatías hiliares derechas de reciente aparición. Restantes adenopatías mediastínicas y supraclaviculares izquierdas sin variaciones significativas de tamaño. Bocio nodular.